TC DE TÓRAX

HALLAZGOS:
Árbol traqueo-bronquial principal permeable. Engrosamiento nodular de la pared traqueal y bronquial de similar magnitud respecto a examen previo. No se observa imágenes de condensación. El nódulo endobronquial descrito en estudio previo en el segmento lingular inferior, prácticamente ha desaparecido. Opacidad nodular en vidrio esmerilado en el segmento posterior del lóbulo superior derecho de 3 mm, sin cambios significativos (imagen 121) Regresión completa de opacidad en vidrio esmerilado en el segmento lateral del lóbulo medio, descrita en estudio previo. Nódulo solido de 10 x 8 mm en segmento basal anteromedial del lóbulo inferior izquierdo, no visible en estudio previo (imagen 212) Superficies pleurales y pericardio sin alteraciones. Corazón de tamaño normal. Mínima cantidad de líquido pericárdico. Grandes vasos mediastínicos de trayecto y calibre normales. No se observa linfonodos mediastínicos aumentados de tamaño. Esqueleto torácico sin lesiones traumáticas ni infiltrativas evidentes.

IMPRESIÓN:
Nódulo solido en lóbulo inferior izquierdo, no visible previamente, que puede corresponder a un implante secundario. Regresión de opacidad en vidrio esmerilado del lóbulo medio y del nódulo endobronquial lingular. Engrosamiento de la pared traqueal, sugerente de traqueobroncopatía osteocondroplástica sin cambios. Resto sin variaciones significativas.